Informe de TC de tórax

Hallazgos:
Aorta torácica de trayecto y calibre conservados, sin signos de hematoma mural ni flap de disección. Medidas de la aorta: · Plano valvular: 26 mm · Plano sinusal: 31 mm. · Unión sinotubular: 25 mm. · Aorta ascendente: 29 mm. · Arco aórtico: 24 mm. · Istmo aórtico: 23 mm. · Aorta descendente en su tercio medio: 21 mm. · Aorta infra diafragmática: 20 mm. Placa de ateroma que produce estenosis cercana al 50% en el origen de la arteria subclavia izquierda. Tronco de la arteria pulmonar de calibre conservado, presenta un diámetro de 21 mm. Sus ramas principales y segmentarias sin evidencia de trombos. Dilatación de la vena ácigos. Corazón de tamaño normal. Calcificaciones de arterias coronarias. Masa sólida que se extiende desde la glándula suprarrenal izquierda, a través de la vena cava inferior hasta el lumen de la aurícula derecha, y que sobrepasa el plano valvular tricuspideo, insinuándose en el ventrículo derecho durante la diástole ventricular. Derrame pleural derecho de leve cuantía con densidad líquida. No se observa derrame pericárdico. Linfonodo paraesofágico izquierdo de 10 mm. Árbol tráqueo bronquial principal permeable. No se identifican focos de condensación. Opacidades nodulares en vidrio esmerilado de 6 y 7 mm en segmento basal posterior del lóbulo inferior derecho.

Impresión:
Masa sólida neoplásica que se extiende desde la glándula suprarrenal izquierda hasta el lumen auricular derecho. Derrame pleural derecho leve. Opacidades nodulares del lóbulo inferior derecho de naturaleza indeterminada. Ateromatosis coronaria y de troncos supraaórticos.